TC de tórax
Hallazgos: Engrosamiento parietal del esófago, que compromete desde el nivel de las venas pulmonares superiores, en una extensión céfalo caudal de aproximadamente 4 cm, alcanzando un diámetro total del esófago de 3,5 cm, desplaza ligeramente la pared posterior de la aurícula izquierda. Hay numerosos linfonodos paratraqueales y peri esofágicos, ninguno mayor de 10 mm de diámetro. Tráquea y bronquios principales permeables. En el parénquima pulmonar se advierte compromiso difuso caracterizado por fino retículo intra lobulillar, de distribución preferentemente cortical, sin gradiente céfalo caudal significativo. No hay signos de panalización. El nódulo no calcificado de 2 mm en el segmento lingular superior. Pequeña densidad lineal, de aproximadamente 3 mm en el plano cisural mayor a derecha y otro de similares características en el plano cisural menor, ambas de aspecto benigno. No se observa masas pulmonares. No se observa derrame pleural. Estructuras vasculares mediastínicas de calibre normal. Corazón de tamaño normal, no observo alteraciones pericárdicas. Extensas calcificaciones de las arterias coronarias.
Impresión: Lesión del esófago distal que según antecedentes corresponde a Tu espinocelular. Enfermedad pulmonar difusa, sin caracteres de UIP. Ateromatosis coronaria.